TC de tórax
Hallazgos: Árbol tráqueo-bronquial principal permeable. Grandes vasos mediastínicos de trayecto y calibre normal. Pulmones bien insuflados, sin imágenes de condensación ni nódulos. No se observa derrame pleural. No se observa linfonodos mediastínicos aumentados de tamaño. Corazón de tamaño normal. Esqueleto torácico sin alteraciones. Aumento de diámetro de vena yugular externa derecha, de contenido denso por contraste. Nódulo por delante del cartílago cricoides de 16 mm hiperdenso. Nódulo de 18 mm cervical izquierdo inferior (grupo IV). Nódulo adyacente a la traquea de 19 mm.
Impresión diagnóstica: Adenopatías cervicales.